TOMOGRAFÍA COMPUTADA DE TÓRAX
ANTECEDENTES CLÍNICOS: Bronquiectasias, Hospitalización reciente. Observación neumonía, bronquiectasias infectadas. No se cuenta con tomografía del 23-03-19 para comparar.
DESCRIPCIÓN DE HALLAZGOS: Tráquea y bronquios fuentes permeables. Engrosamiento difuso de las paredes bronquiales, con mayor compromiso en lóbulos inferiores asociado, con impactación mucosa y leve patrón en mosaico con atrapamiento aéreo, de similar cuantía. Bronquiectasias cilíndricas en lóbulo medio, língula y lóbulos inferiores. Numerosos nódulos centrolobulillares con disposición en árbol en brote, distribuidos de forma difusa en todos los lóbulos, con mayor compromiso de las bases pulmonares, de leve mayor cuantía, confluyendo, formando pequeñas condensaciones en los segmentos basales posteriores, segmento lateral del lóbulo medio y basal lateral izquierdo, de mayor cuantía. Atelectasia crónica del segmento medial del lóbulo medio, sin cambios. No ha aparecido neumotórax ni derrame pleural. Pericardio sin alteraciones. Corazón de tamaño normal. Grandes vasos mediastínicos de calibre y trayecto conservado. Las placas ateroma calcificadas del arco aórtico. No observo linfonodos mediastínicos mayores de 10 mm. Secuela de fractura del aspecto anterior del sexto arco costal izquierdo, dura del aspecto posterior del quinto arco costal derecho, con signos de consolidación en evolución. Espondilosis dorsal.
IMPRESIÓN: Extensa bronquiolitis infecciosa bilateral de leve mayor cuantía que en estudio previo. Bronquiectasias bilaterales. Resto sin cambios.